Hallazgos: Árbol tráqueo-bronquial principal permeable. Leve engrosamiento bronquial. No se observan imágenes de condensación ni nódulos sospechosos. Superficies pleurales y pericardio sin alteraciones. No se observa derrame pleural. Grandes vasos mediastínicos de trayecto normal. Leve dilatación de la aorta ascendente. Tronco de la arteria pulmonar de calibre normal. Ateromatosis cálcica aortocoronaria y de los vasos supraaórticos. Corazón de tamaño normal. Escaso líquido pericárdico. No se observan linfonodos mediastínicos ni hiliares aumentadas tamaño. No se observan lesiones traumáticas ni destructivas en esqueleto torácico. Cambios degenerativos de la columna dorsal.
Impresión: Examen sin evidencia diseminación torácica. Ateromatosis cálcica aortocoronaria y los vasos supraaórticos. Cambios degenerativos de columna dorsal.